INFORME DE TC DE TÓRAX
HALLAZGOS: Se logra adecuado contraste del tronco de la arteria pulmonar y sus ramas. Se observa imagen de trombo que ocluye parcialmente la arteria del segmento apical, anterior y posterior del lóbulo superior derecho. Además se observa imagen de trombo a nivel de arteria segmento posterior basal y lateral basal de lóbulo inferior derecho. Relación VD/VI es de 1, Árbol tráqueo-bronquial principal permeable. Grandes vasos mediastínicos de trayecto y calibre normal. Pulmones bien insuflados, sin sombras de condensación ni nódulos. Pequeñas bronquiectasias a nivel de segmento posterior basal de ambos lóbulos inferiores. Persiste pequeña área en vidrio esmerilado a nivel de segmento basal anterior de lóbulo inferior derecho de carácter inespecífico. No se observa derrame pleural. No se observa linfonodos mediastínicos aumentados de tamaño. Corazón de tamaño normal.
IMPRESIÓN: TEP en segmentos descritos.